INFORME DE TC DE TÓRAX
DESCRIPCIÓN DE HALLAZGOS: Árbol bronquial principal permeable. Traqueocele posterolateral derecho de 6mm en la porción cervical de la tráquea. No se observa focos de condensación. La opacidad focal en vidrio esmerilado peribroncovascular localizada en segmento superior del lóbulo inferior derecho se observa de similar tamaño y características morfológicas que en estudio previo, mide 22 mm medido en el plano coronal (Imagen 136). Restantes nódulos en vidrio esmerilado bilaterales descritos previamente no muestran variaciones. No han aparecido otros nódulos. Pequeños nódulos calcificados bilaterales benignos y otros pequeños nódulos sólidos menores de 5 mm, sin cambios. Leve enfisema pulmonar paraseptal y trazas de enfisema centroacinar. Atelectasias bibasales subsegmentarias. Tenue vidrio esmerilado periférico subpleural bibasal, sin bronquiectasias por tracción ni panalización, que no ha variado. No se observa derrame pleural. Corazón de tamaño conservado. Calcificaciones coronarias y en el anillo mitral. El pericardio sin alteraciones. Grandes vasos mediastínicos de calibre y trayecto normal. Ateromatosis calcificada de la raíz, arco aórtico y aorta descendente. Hernia hiatal por deslizamiento. No se observan adenopatías mediastínicas. Cambios degenerativos de columna dorsal y lumbar. Lesiones hipodensas de aspecto quístico renales y hepáticas. Nódulo suprarrenal izquierdo con densidad de -9 UH, de 25 mm, compatible con adenoma.
IMPRESIÓN DIAGNÓSTICA: Nódulos subsólidos pulmonares bilaterales persistentes, con lesión dominante en el lóbulo inferior derecho, de similares características que en estudio previo. Leve enfisema pulmonar y vidrio esmerilado periférico bibasal, que puede estar en contexto de enfermedad pulmonar relacionada con hábito tabáquico (neumonía intersticial descamativa). Ateromatosis aórtica y coronaria. Hernia hiatal.